Hallazgos:
Árbol traqueobronquial principal permeable. No se observa focos de condensación. Se han hecho evidentes numerosos nódulos pulmonares sólidos, de distribución al azar y han aumentado levemente de tamaño algunos de los nódulos pulmonares descritos en el estudio previo. Por ej. El nódulo del segmento apical del lóbulo superior derecho mide 6 mm (I:45) versus 4 mm en estudio previo y el nódulo de la língula mide 7 mm (I:121) versus 5 mm en estudio previo. Superficies pleurales y pericardio sin alteraciones. Corazón de tamaño normal. Grandes vasos mediastínicos de trayecto y calibre normales. El tronco de la arteria pulmonar mide aproximadamente 25 mm. Ateromatosis cálcica de la aorta y arterias coronarias. No se observa adenopatías mediastínicas ni axilares. No hay evidencia de lesiones óseas traumáticas ni destructivas en el esqueleto visualizado.

Impresión:
Nódulos pulmonares bilaterales mayores en número y tamaño que en estudio previo, compatibles con metástasis. Ateromatosis aorto-coronaria.